Tomografía computada de tórax
Hallazgos: Tráquea y bronquios principales permeables. Aorta y arteria pulmonar de calibre normal. Corazón de tamaño normal. No observo adenopatías mediastínicas. No hay adenopatías hiliares ni supraclaviculares. No hay derrame pleural ni pericárdico. Diminutas opacidades lineales subpleurales en ambos campos. No observo nódulos pulmonares sospechosos. Reservorio de quimioterapia en pared torácica superior derecha, con extremo distal de catéter en vena cava superior.
Impresión: Estudio sin evidencia de diseminación actual de primario conocido al tórax.